TC de tórax
Hallazgos: Árbol tráqueo-bronquial principal permeable. Numerosos nódulos pulmonares bilaterales de entre 4 y 6 mm en ambos campos, mas abundantes en las bases. Grandes vasos mediastínicos de trayecto y calibre normal. Ateroma mixto del arco aortico. Pulmones bien insuflados, sin imágenes de condensación ni nódulos. No se observa derrame pleural. Linfonodos mediastínicos de hasta 8 mm paratraqueales. Adenopatia de 11 mm en hilio derecho. Corazón de tamaño normal. Imagen sospechosa de trombo en orejuela de aurícula izquierda. Fractura costal consolidada en arco posterior C10 izquierda.
Impresión: Sugerente de implantes secundarios pulmonares. Adenopatia hilio derecho. Posible trombo AI.